TC de tórax

Hallazgos:
En el tercio distal de la traquea se observa un engrosamiento parietal asimétrico, nodular, lateralizado a derecha que protruye hacia el lúmen sin obstrucción significativa y se proyecta hacia el mediastino, perdiendo la definición de la pared a este nivel. La lesión mide 16 x 19 x 10 mm en los ejes coronal, AP y transversal respectivamente. Con uso de contraste su densidad es heterogénea. Nódulo sólido con broncograma aéreo de 7 mm en segmento lateral de lóbulo medio. Nódulos sólidos de 6 mm en segmentos basales anteriores de ambos lóbulos inferiores. No se observan imágenes de condensación No se observa derrame pleural ni neumotórax. Linfonodo paratraqueal superior derecho de hasta 10 mm. Leve dilatación del tronco de la arteria pulmonar y de la aorta ascendente. Corazón de tamaño normal. Hernia de Bochdalek con contenido adiposo que corresponde a la imagen descrita en la radiografía. Hemangioma de cuerpo vertebral T11. Nódulo tiroideo istmico de 14 mm

Impresión diagnóstica:
Engrosamiento parietal traqueal sospechosa de una lesión neoplásica. Se sugiere estudiar en forma dirigida. Nódulo pulmonares naturaleza indeterminada. Leve dilatación del tronco de la arteria pulmonar. Leve dilatación de la aorta ascendente. Hernia de Bochdalek izquierda.